Descripción de hallazgos:
Árbol tráqueo-bronquial principal permeable. Grandes vasos mediastínicos de trayecto normal. Dilatación de la arteria pulmonar, mide 35 mm. Placas ateromatosas en aorta descendente, con áreas calcificadas. Pulmones bien insuflados, sin imágenes de condensación, densidades reticulares periféricas bilaterales. Se observa nódulo de 4 mm en lóbulo superior derecho y patrón de atenuación en mosaico en ambos lóbulos inferiores. Ya no se observa nódulo del núcleo del LSD (5 mm en examen previo). No se observa derrame pleural. No se observa linfonodos mediastínicos aumentados de tamaño. Corazón de tamaño normal.

Impresión diagnóstica:
Nódulo de naturaleza indeterminada en lóbulo superior derecho, más pequeño que en examen previo, otro nódulo ha desaparecido. Dilatación de arteria pulmonar. Asociado a patrón de atenuación en mosaico. Ateromatosis de la aorta.